Tomografía computada de tórax
Hallazgos: Árbol traqueo-bronquial principal permeable. Pulmones sin imágenes de condensación ni nódulos sospechosos. Persiste sin cambios la pequeña opacidad nodular en vidrio esmerilado de 7 mm del lóbulo inferior derecho (imagen 237). Superficies pleurales y pericardio sin alteraciones. Corazón de tamaño normal. Grandes vasos mediastínicos de trayecto y calibre normales. No se observan linfonodos mediastínicos aumentados de tamaño. Esqueleto torácico sin lesiones traumáticas ni infiltrativas. Nódulo cutáneo dorsal derecho sin cambios en los controles.
Impresión: Examen sin hallazgos de diseminación secundaria de primario conocido.